Informe de TC de tórax
Hallazgos: Vía aérea principal permeable. No se observa condensaciones ni nódulos pulmonares. Tampoco derrame pleural. Leve aumento difuso de tamaño de la glándula tiroides. Grandes vasos mediastínicos permeables y de calibre normal, con placas de ateroma calcificadas y no calcificadas aórticas y en el origen de troncos supraaórticos. Corazón de tamaño normal, calcificaciones coronarias, no se observa derrame pericárdico. Sin lesiones óseas de aspecto agresivo. No se observa adenopatías.
Impresión: Sin evidencias de diseminación torácica. Ateromatosis aortocoronaria. Bocio leve.